Informe de TC de tórax
Descripción de hallazgos: Vía aérea principal permeable. No se observa focos de condensación. Persisten atelectasias subsegmentarias y bandas parenquimatosas bilaterales de aspecto residual sin cambios. Nódulo de 4 mm en el segmento superior del lóbulo inferior izquierdo, sin cambios. No han aparecido nuevos nódulos. No se observa derrame pleural. Grandes vasos mediastínicos permeables, con algunas placas de ateroma parietales aórticas y en troncos supraaórticos. Corazón de tamaño conservado. Mínima cantidad de líquido pericárdico. Linfonodos mediastínicos de tamaño normal. Pequeño linfonodo hiliar izquierdo de 7 mm, sin variaciones. Reservorio subcutáneo torácico anterior derecho con catéter con extremo en vena cava superior. Esqueleto torácico sin lesiones destructivas.
Impresión: Examen sin cambios significativos respecto a examen de febrero 2015.